Descripción de hallazgos: Árbol traqueobronquial principal permeable. Opacidades en vidrio esmerilado de distribución centrolobulillar, muchos de ellos con morfología en “árbol en brote”, de distribución central y que comprometen todos los lóbulos pulmonares. Algunos pequeños focos condensantes periféricos, principalmente en el lóbulo superior izquierdo. Mínimo engrosamiento septal liso basal derecho. Superficie pleural sin alteraciones. Grandes vasos mediastínicos de calibre normal. Corazón de tamaño normal. Leve cantidad de líquido pericárdico. No se identifican linfonodos mediastínicos aumentados de tamaño. No se observan lesiones óseas de aspecto agresivo. Vesícula biliar con contenido denso. Riñones de tamaño disminuido, con múltiples focos de adelgazamiento parenquimatosos. Catéter venoso central derecho con extremo distal en unión de cavo atrial. Nódulo bilobulado con densidad tejido adiposo en el tejido mamario izquierdo, posiblemente lipoma.
Impresión: Compromiso pulmonar centrolobulillar bilateral, que puede corresponder a enfermedad inflamatoria-infecciosa o a hemorragia alveolar. Leve derrame pericárdico. Signos de nefropatía crónica bilateral.